INFORME DE TC DE TÓRAX
HALLAZGOS: Árbol traqueo bronquial principal permeable. Pequeños divertículos traqueales bilaterales en región subcarinal. No se observa imágenes de condensación. Nódulo calcificado paracisural izquierdo, benigno. Nódulo de 4 mm en el segmento superior del lóbulo inferior derecho (imagen 118), sin cambios. No se observa otros nódulos. Grandes vasos mediastínicos de calibre y trayecto normales. Pericardio sin alteraciones. No se observa derrame pleural. Corazón de tamaño normal. No se observa adenopatías mediastínicas. Esqueleto torácico sin lesiones de aspecto agresivo.
IMPRESIÓN DIAGNÓSTICA: Pequeño nódulo pulmonar del lóbulo inferior derecho de naturaleza indeterminada, sin cambios.